Informe de TC de tórax
Hallazgos: Vía aérea central principal permeable. No se observan focos de condensación ni nódulos sospechosos. Pequeña opacidad nodular poligonal de 3 mm en la periferia del lóbulo inferior derecho, con aspecto de un linfonodo intrapulmonar. Corazón de tamaño normal. Pericardio fino, sin derrame. Superficies pleurales sin alteraciones. No se aprecia derrame pleural. Grandes vasos mediastínicos de calibre y trayecto conservados. Esqueleto torácico sin lesiones agresivas evidentes. Esófago con contenido líquido aéreo.
Impresión: Estudio sin hallazgos patológicos, en particular no se identifican elementos sugerentes de enfermedad pulmonar intersticial ni serositis.